TC de tórax
Descripción de hallazgos: Vía aérea principal permeable. Persiste leve engrosamiento las paredes bronquiales e impactación mucosa en bronquios del segmento superior del lóbulo inferior derecho. Resolución prácticamente total de las opacidades nodulares centrolobulillares del lóbulo medio y del segmento basal medial del lóbulo inferior derecho. Persisten las atelectasias y diminución de volumen de los segmentos medial del LM y medial del LID, asociadas a leve dilatación bronquial distal. Bandas atelectásicas bibasales sin cambios significativos. No se observa nódulos pulmonares sospechosos. No se observa derrame pleural ni pericárdico. Corazón de tamaño normal. Tenues calcificaciones en arterias coronarias. Grandes vasos mediastínicos de calibre conservado. No se identifica adenopatías mediastínicas. Pequeño nódulo hipodenso tiroideo izquierdo sin cambios. No se han agregado lesiones óseas traumáticas ni destructivas.
Impresión: Resolución prácticamente total de las opacidades centrolobulillares de aspecto inflamatorio-infeccioso del lóbulo medio e inferior derecho. Resto del estudio sin cambios significativos.